HALLAZGOS: Árbol tráqueo-bronquial principal permeable. Grandes vasos mediastínicos de trayecto y calibre normal. No se observan imágenes de condensación ni nódulos. Leve a moderado derrame pleural izquierdo asociado a atelectasia pasiva de segmentos adyacentes. Fenómenos hipoventilatorios basales derechos. No se observa linfonodos mediastínicos aumentados de tamaño. Corazón de tamaño normal.
IMPRESIÓN DIAGNÓSTICA: Leve a moderado derrame pleural izquierdo. Atelectasia en el lóbulo inferior izquierdo asociado al derrame